Hallazgos:
Árbol traqueo-bronquial principal permeable. Pulmones hipoinsuflados, con extensa condensación que compromete el lóbulo inferior derecho y parcialmente el lóbulo medio, asociado a importante derrame pleural ipsilateral no tabicado. Bandas atelectásicas basales izquierdas, asociado a leve derrame pleural. Superficies pleurales y pericardio sin alteraciones. Corazón aumentado de tamaño. Pericardio sin alteraciones significativas. Grandes vasos mediastínicos de trayecto y calibre normales. No se observan linfonodos mediastínicos aumentados de tamaño. Cambios degenerativos en la columna dorsal.

Impresión diagnóstica:
Foco de condensación de lóbulo inferior derecho y lóbulo medio, asociado a extenso derrame pleural no tabicado. Bandas atelectasicas basales izquierdas, asociado a leve derrame pleural.